TC DE TÓRAX
DESCRIPCIÓN DE HALLAZGOS: Árbol traqueo-bronquial principal permeable. Leve engrosamiento parietal bronquial difuso, con algunas impactaciones mucosas en la vía aérea periférica. Pulmones adecuadamente insuflados, sin imágenes de condensación ni nódulos sospechosos. Pequeño quiste pulmonar aéreo de 7 mm en el segmento basal lateral del LID. Superficies pleurales y pericardio sin alteraciones. Corazón de tamaño normal. Calcificación de arterias coronarias. Grandes vasos mediastínicos de trayecto y calibre normales. Placas de ateroma parcialmente calcificadas en la aorta y troncos supraaórticos. No se observan linfonodos mediastínicos ni axilares aumentados de tamaño. Esqueleto torácico sin lesiones infiltrativas ni traumáticas.
IMPRESIÓN: Estudio sin evidencias de neumonía. Ateromatosis aortocoronaria.